HALLAZGOS:
Árbol tráqueo-bronquial principal permeable. Algunas imágenes traqueales, que se movilizan con la tos. Leve engrosamiento bronquial difuso. No se observan imágenes de condensación. Nódulo de 4 mm en el lóbulo medio (imagen 186), sin cambios. Han regresado los nódulos centrilobulillares descritos en estudio previo. Leve engrosamiento septal liso bibasal, similar al estudio previo. Superficies pleurales y pericardio sin alteraciones. No se observa derrame pleural. Grandes vasos mediastínicos de trayecto y calibre normal. Corazón de tamaño normal. Adenopatía hiliar derecha de 12 mm, de leve menor tamaño que en estudio previo (antes 14 mm). Progresión de las lesiones escleróticas de los cuerpos vertebrales y sus elementos posteriores, esternales, costales, escapulares y claviculares. Reservorio de quimioterapia en la región pectoral derecha, con extremo distal del catéter en la vena cava superior.

IMPRESIÓN:
Progresión de las lesiones escleróticas óseas difusas. Nódulo pulmonar del lóbulo medio de similar tamaño.